INFORME DE TC DE TÓRAX
ANTECEDENTES: Control neumonía por Pneumocistis jiroveci. Sospecha de TEP. Se compara con examen del 06/05/2019.
HALLAZGOS: Examen técnicamente adecuado con correcta opacidad de arteria pulmonar y sus ramas. No se observa defectos de llene en arterial pulmonar y sus ramas sugerentes de trombos. El tronco arteria pulmonar mide 25 mm. No se observa signos de sobrecarga ventricular derecha. No se identifica derrame pericárdico. Grandes vasos mediastínicos de calibre normal. Ateromatosis aórtica y coronaria. Pectus excavatum sin cambios. Árbol traqueobronquial principal permeable. Respecto de tomografía previa ha disminuido el compromiso pulmonar en vidrio esmerilado y han aumentado los pequeños focos de condensación periféricos, de predominio en lóbulos inferiores. Leve hidroneumotórax derecho. No observo linfonodos mediastínicos aumentados de tamaño. No identifico lesiones óseas de carácter destructivo. Sonda enteral avanzada a abdomen. Reservorio subcutáneo pectoral derecho, con extremo de catéter en vena cava superior. El catéter yugular derecho también con extremo en vena cava superior.
IMPRESIÓN: Examen sin evidencias de tromboembolismo pulmonar. Disminución del vidrio esmerilado y aumento de los focos de condensación bilaterales. Leve hidroneumotórax derecho. Resto sin variaciones significativas.